TC DE TÓRAX

HALLAZGOS:
Tráquea y bronquios principales permeables. No se observan focos de condensación ni nódulos pulmonares. No se identifica derrame pleural. Pericardio sin alteraciones. Corazón de tamaño normal. Grandes vasos mediastínicos de calibre conservado. No se observan linfonodos mediastínicos mayores a 10 mm. No se observan lesiones óseas traumáticas ni destructivas.

IMPRESIÓN:
Examen sin evidencia de diseminación torácica.